TC de tórax

Descripción de hallazgos:
Árbol tráqueo-bronquial principal permeable. Grandes vasos mediastínicos de trayecto y calibre normal. Pulmones bien insuflados, sin imágenes de condensación ni nódulos. No se observa derrame pleural. No se observa linfonodos mediastínicos aumentados de tamaño. Corazón de tamaño normal. Calcificaciones parietales en arco aórtico y coronarias. La aorta ascendente no presentan placas ateromatosas.

Impresión:
Ateromatosis calcica de la aorta y calcificaciones de arterias coronarias.